Informe de TC de tórax
Hallazgos: Vía aérea principal permeable. Leve engrosamiento septal de las paredes bronquiales. No se observa imágenes de condensación Enfisema paraseptal sustancial, con bula apical derecha de 20 mm y leve enfisema centroacinar. Algunos pequeños nódulos pulmonares bilaterales periféricos de hasta 6 mm (el mayor en el segmento basal lateral del lóbulo inferior izquierdo, imagen 222). Cisura accesoria en el lóbulo superior izquierdo. Grandes vasos mediastínicos de calibre normal. Placas de ateroma calcificadas parietales aórticas. Corazón de tamaño normal. Calcificaciones coronarias. No se observa derrame pericárdico. Linfonodos mediastínicos normales. Sin lesiones óseas de carácter agresivo. Calcificación puntiforme en el seno renal izquierdo. Nódulos denso de aspecto quístico en el segmento hepático VI de 20 mm y exofítico en el riñón izquierdo en el polo superior de 32 mm.
Impresión: Enfisema pulmonar. Pequeños nódulos pulmonares bilaterales de naturaleza indeterminada. Ateromatosis aortocoronaria.